TC de tórax

Hallazgos:
Arbol traqueobronquial principal permeable. Derrame pleural izquierdo de leve a moderada cuantía, con densidad en rango líquido, sin evidente engrosamiento pleural. Atelectasia pasiva en el lóbulo inferior izquierdo asociado al derrame. No se observan nódulos pulmonares sospechosos. Tamaño del corazón normal. Placa ateromatosa cálcica en aorta descendente y arterias coronarias. Grandes vasos mediastínicos de trayecto y calibre normal. Calcificación en el trayecto de la vena cava superior proximal. No es posible evaluar la permeabilidad del vaso con este examen sin uso de contraste. No se observan linfonodos mediastínicos aumentados de tamaño. Esqueleto torácico sin lesiones. Circulación colateral superficial.

Impresión:
Derrame pleural izquierdo de leve a moderada cuantía. Aterosclerosis aórtica y coronaria.